Antecedentes clínicos:
Neoplasia próstata. Control.

Descripción de hallazgos:
Tráquea y bronquios permeables. No se observan focos de condensación o nódulos mayores de 3 mm. No se observa derrame o engrosamiento pleural. Aorta torácica y arteria pulmonar de calibre conservado. Corazón de tamaño normal. No se observan adenopatías hiliares o mediastínicas. Lesiones óseas escleróticas sin cambios.

Impresión:
Lesiones óseas escleróticas compatibles con metástasis, sin cambios.